Tomografía computada de tórax
Hallazgos: Vía aérea central permeable. No se observan focos de condensación ni nódulos sospechosos. Nódulo calcificado a 3 mm en el segmento basal posterior del lóbulo inferior izquierdo, benigno. Superficies pleurales sin alteraciones. Grandes vasos mediastínicos de trayecto y calibre normales. Corazón de tamaño normal. No se observa derrame pericárdico. No se observan adenopatías mediastínicas, hiliares ni axilares. Esqueleto torácico sin lesiones óseas traumáticas ni infiltrativas evidentes. Cambios degenerativos en columna dorsal. Tiroides de tamaño conservado con dos lesiones nodulares, la de mayor tamaño en el lóbulo tiroideo izquierdo mide 12 mm con pequeñas calcificaciones.
Impresión: Estudio sin evidencia diseminación intratorácica del primario conocido. Nódulos tiroideos, que pueden ser mejor caracterizados con ecografía de estimarse clínicamente necesario.